Hallazgos: Tráquea y bronquios principales permeables. En el parénquima pulmonar se advierte dos nódulos pulmonares no calcificados, ambos de 3 mm, ubicados en el segmento superior del lóbulo inferior derecho. No observo focos de condensación ni masas pulmonares. Hay signos de enfermedad intersticial. Estructuras vasculares mediastínicas de calibre normal, no hay adenopatías mediastínicas. Corazón de tamaño normal. No hay alteraciones pericárdicas. No se observa derrame pleural.
Impresión diagnóstica: Dos nódulos pulmonares de aspecto más probablemente benigno dado su pequeño tamaño.